Hallazgos: Árbol traqueo-bronquial principal permeable. Pulmones hipoinsuflados, sin imágenes de condensación ni nódulos mayores de 3mm. Superficies pleurales y pericardio sin alteraciones. Corazón de tamaño normal. Grandes vasos mediastínicos de trayecto y calibre normales, con algunas placas ateromatosas aorticas y de troncos suproaorticos. No se observan linfonodos mediastínicos aumentados de tamaño, algunos de ellos calcificados. Se identifica solución de continuidad en el aspecto mas anterior del arco anterior de la 4ta a 6ta costilla derecha, cercana a la unión costocondral. Acuñamiento de los cuerpos vertebrales de T4 y T10, con esclerosis asociada. Se observan lesiones focales hepáticas hipodensas en ambos lóbulos, de hasta 30 mm. Imagenes nodulares en el tercio medio del riñón derecho hiperdensa, e hipodensa a izquierda, no caracterizable en este estudio no contrastado.
Impresión diagnóstica: Fractura reciente del arco anterior de la 4ta a 6ta costilla derecha. Fractura por aplastamiento de los cuerpos vertebrales de T4 y T10. Lesiones focales hepáticas y renales bilaterales, no caracterizables en este estudio.